HALLAZGOS: Tráquea y bronquios principales permeables. No se observan focos de condensación pulmonar. No hay signos de derrame pleural ni de neumotórax. En el lóbulo superior derecho, en relación a la cisura menor, y en segmento ápico posterior del lóbulo superior izquierdo se observa dos nódulos no calcificados de 3 mm, cada uno. Aorta y grandes vasos permeables, de calibre normal. La aorta ascendente mide 3,5 cm. y la descendente 2,6 cm. no se ve calcificación aortica. Como variante hay origen conjunto del tronco braquicefalico y la carótida común izquierda. Corazón aumentado de tamaño. Válvula protésica aórtica metálica. No se observa derrame pericárdico. No hay adenopatías mediastínicas. Suturas con alambres metálicos de esternotomía media.
IMPRESIÓN: Pequeños nódulos pulmonares de aspecto indeterminado. Válvula aórtica protésica. Cardiomegalia.